INFORME DE TC DE TÓRAX
DESCRIPCIÓN DE HALLAZGOS: Tráquea y bronquios principales permeables y de calibre normal. Opacidades de aspecto atelectásico basal bilateral y banda lineal de aspecto atelectásico en la língula y el lóbulo medio. No se observan focos de condensación. No se visualizan signos de congestión vascular pulmonar en este estudio. Superficies pleurales normales, sin derrame. Grandes vasos de calibre y configuración normal. Ateromatosis aórtica. Corazón de tamaño conservado. En el mediastino se observan linfonodos paratraqueales superiores levemente aumentados de tamaño, los mayores de 10 mm. Adenopatías paracardíacas, de hasta 1.2 cm. de diámetro mayor. Venas yugulares subclavias, tronco innominado y vena cava superior permeables y de calibre normal. Adenopatías axilares bilaterales, la mayor de ellas de 1.8 cm. de diámetro mayor. Hepatoesplenomegalia.
IMPRESIÓN: Adenopatías mediastínicas superiores, axilares y paracardíacas. Opacidades de aspecto atelectásico basal bilateral. Ateromatosis aórtica.